INFORME DE TC DE TÓRAX

HALLAZGOS:
Árbol traquebronquial principal permeable. No se observa focos de condensación. Han aparecido extensas opacidades en vidrio esmerilado peribroncovasculares y períféricas, distribuidas en forma difusa en ambos campos pulmonares, de predominio en el tercio medio e inferior, asociadas a algunas opacidades lineales y reticulares, bronquiectasias y bronquiolectasias por tracción. No se observa panal. Nódulo calcificado pulmonar izquierdo, sin cambios. No se observa derrame pleural ni neumotórax. Algunas placas de ateroma calcificadas en aorta y en la bifurcación del trono arterial braquiocefálico derecho. Las venas yugular interna y braquiocefálica izquierdas son pequeñas, ¿trombosis crónica?. Corazón de tamaño normal. Calcificaciones en las arterias coronarias. Linfonodos mediastínicos de tamaño normal. Pequeña hernia hiatal por deslizamiento y hernia diafragmática posterior derecha sin complicaciones, sin cambios con respecto al estudio previo. Aplastamiento vertebral de T6 y L1 sin cambios. Deformidad del tercio proximal del cuerpo esternal, posiblemente secuelar traumática.

IMPRESIÓN DIAGNÓSTICA:
Enfermedad pulmonar intersticial difusa, con elementos de fibrosis, inconsistente con UIP, de significativa mayor extensión que en estudio previo. Considerar entre las posibilidades diagnósticas alveolitis extrínseca y toxicidad por drogas. Resto sin cambios.